INFORME DE TC DE TÓRAX
HALLAZGOS: Tráquea y bronquios principales permeables. Pequeño nódulo de 3 mm en el lóbulo inferior izquierdo, de aspecto tomográfico indeterminado. No se observan focos de condensación, atelectasia ni signos de neumopatía intersticial. Grandes vasos de configuración y calibre conservado. Corazón de tamaño normal. No se observa derrame pericárdico. Linfonodos hiliares y mediastínicos de tamaño normal.
IMPRESIÓN DIAGNÓSTICA: Pequeño nódulo pulmonar izquierdo de aspecto tomográfico indeterminado. No se observan otros hallazgos.